TC de tórax
Descripción de hallazgos: Árbol tráqueo bronquial principal permeable. En el segmento lateral del lóbulo inferior derecho se observa una masa periférica de 43 mm de diámetro mayor en cuyos bordes se incurvan las estructuras broncovasculares. En el segmento medial del lóbulo medio se visualiza un nódulo de 19 mm de diámetro de similares características. Moderado derrame pleural derecho. Pericardio sin alteraciones. Corazón de tamaño normal. Grandes vasos mediastínicos de trayecto y calibre normales. No se observa linfonodos mediastínicos de tamaño aumentado. Esqueleto torácico sin lesiones destructivas evidentes. Signos de daño hepático crónico Várices esofágicas prominentes.
Impresión: Hallazgos compatibles con atelectasia redonda del LID y LM. Moderado derrame pleural derecho. Signos de daño hepático crónico e hipertensión portal.